Tomografía computada de tórax
Hallazgos: Vía aérea principal permeable. No se identifica focos de condensación ni nódulos pulmonares mayores de 5 mm. Superficies pleurales y pericardio sin alteraciones. Corazón de tamaño normal. Escasa ateromatosis coronaria calcificada. Grandes vasos mediastínicos de calibre normal. Ateromatosis aórtica parcialmente calcificada. No se observan linfonodos mediastínicos aumentados de tamaño. Esqueleto torácico sin evidencia lesiones traumáticas. Cambios degenerativos intervertebrales multisegmentarios de predominio los segmentos dorsales medios y bajos.
Impresión: Tomografía computada de tórax sin evidencia de lesión traumática.